HALLAZGOS: Tráquea y bronquios principales permeables. No se identifica focos de condensación pulmonar. Nódulo de 8 mm en lóbulo medio (imagen 200) y nódulo de 4 mm en lóbulo superior derecho (imagen 85), con calcificaciones centrales, de aspecto benigno, sin cambios. No se observa otros nódulos mayores a 4 mm. Pleura y pericardio sin alteraciones. Corazón de tamaño normal. Grandes vasos mediastínicos de calibre y trayecto normales. Placas de ateroma calcificadas aortocoronarias y en ramas supraaórticas. Linfonodos mediastínicos e hiliares menores a 10 mm. Sin lesiones óseas destructivas.
IMPRESIÓN: Nódulos pulmonares en lóbulos medio y superior derecho de aspecto benigno, sin cambios. Ateromatosis aortocoronaria y de ramas supraaórticas.